TOMOGRAFÍA COMPUTADA DE TÓRAX
DESCRIPCIÓN DE HALLAZGOS: Árbol traqueo-bronquial principal permeable. Signos de lobectomía inferior derecha. No se observa imágenes de condensación. Nódulo subpleural en segmento apicoposterior del lóbulo superior izquierdo, sin cambios significativos (imagen 102). No han aparecido otros nódulos pulmonares. No se observa derrame pleural ni derrame pericárdico. Corazón de tamaño normal. Grandes vasos mediastínicos de trayecto y calibre normales. No se observa linfonodos mediastínicos aumentados de tamaño. Esqueleto torácico sin lesiones traumáticas ni destructivas. Reservorio de quimioterapia en región pectoral izquierda, con extremo distal de catéter insinuado en vena cava superior. Pequeña hernia hiatal por deslizamiento.
IMPRESIÓN DIAGNÓSTICA: Examen sin evidencia de recidiva torácica.